TC de tórax

Hallazgos:
Árbol tráqueo-bronquial principal permeable. Pulmones regularmente insuflados. Pequeños focos de condensación en língula y segmento basal lateral del LII, asociado a bandas atelectásica en segmentos basales del LII y derrame pleural bilateral leve, mayor a izquierda. Engrosamientos septales en segmentos basales de ambos lóbulos inferiores y lóbulo medio. Numerosas adenopatías mediastínicos, la mayor de ellas de 15 mm de diámetro menor paratraqueal izquierda. Adenopatías hiliares izquierdas de hasta 11 mm. Grandes vasos mediastínicos de trayecto y calibre normal. La aorta ascendente mide 33 mm, la descendente mide 26 mm y el tronco de la arteria pulmonar mide 26 mm. Defectos de llene en arteria para el segmento superior del lóbulo inferior izquierdo y la língula. Corazón de tamaño normal. Catéter venoso subclavio derecho con extremo distal en ventrículo derecho.

Impresión:
Signos de tromboembolismo pulmonar. Leve derrame pleural bilateral mayor a izquierda. Condensación basal izquierda subpleural leve y bandas atelectásicas. Adenopatías hiliares izquierdas y mediastínicas